Tomografía computada de tórax

Antecedentes:
Neoplasia gástrica operada.

Hallazgos:
Tráquea y bronquios permeables. No se observan focos de condensación ni nódulos sospechosos. Superficies pleurales sin engrosamientos o derrame. Aorta torácica y arteria pulmonar de calibre conservado. Corazón de tamaño normal. No se observan adenopatías hiliares o mediastínicas. Anastomosis esófago enteral normal. Estructura ósea sin lesiones destructivas o infiltrativas.

Impresión:
Examen sin hallazgos sugerentes de diseminación en el tórax.